Antecedentes clínicos:
Neoplasia gástrica. Obs metástasis pulmonares.

Hallazgos:
Vía aérea permeable. Extenso compromiso fibroso derecho con atelectasia pulmonar. El pulmón izquierdo de estructura normal, sin nódulos sospechosos. Algunas bandas atelectásicas en el lóbulo inferior izquierdo. Leve derrame pleural bilateral. Aorta de trayecto y calibre conservado. Placas de calcio en la pared aórtica y arterias coronarias. Arteria pulmonar aumentada de calibre, mide 33 mm. Corazón de tamaño normal. Vía venosa en vena cava superior. Linfonodo paratraqueal derecho levemente aumentado de tamaño, mide 11 mm. Esófago normal. Leve cantidad de líquido pericárdico. Estructura ósea sin lesiones. Edema de pared torácica.

Impresión:
Examen sin evidencia de diseminación torácica. Extensos cambios fibróticos en el pulmón derecho. Leve derrame pericárdico. Aterosclerosis aórtica y coronaria.